TC de tórax
Hallazgos: Árbol traqueo-bronquial principal permeable. Moderado derrame pleural derecho asociado a condensación parcial del segmento basal posterior y lateral del lóbulo inferior derecho. Pequeñas imágenes de relleno alveolar, árbol en brote y en vidrio esmerilado en el segmento posterior del lóbulo superior derecho. Nódulo de 5 mm en la periferia del segmento basal anterior derecho. Finas bandas atelectásicas basales izquierdas. No se observa derrame. Corazón de tamaño normal. Pericardio sin alteraciones. Grandes vasos mediastínicos de trayecto y calibre normales. La aorta ascendente mide 25 mm y la descendente mide 25 mm. El tronco de la arteria pulmonar mide 24 mm. No se observan linfonodos mediastínicos aumentados de tamaño. Sonda enteral en lumen esofágico, con extremo distal infradiafragmático. Esqueleto torácico sin lesiones.
Impresión diagnóstica: Moderado derrame pleural derecho asociado a condensación de los segmentos pulmonares adyacentes. Las imágenes descritas en el lóbulo superior derecho impresionan de posible origen infeccioso. Pequeño nódulo pulmonar derecho de naturaleza indeterminada. Bandas atelectásicas basales izquierdas.